HALLAZGOS: Árbol tráqueo-bronquial permeable. Como variante anatómica se observa un bronquio traqueal derecho que nace 4 cm sobre la carina, para el segmento apical del lóbulo superior derecho. Pulmones adecuadamente insuflados, sin imágenes de condensación ni nódulos sospechosos. Superficies pleurales y pericardios sin alteraciones. Corazón de tamaño normal. Grandes vasos mediastínicos de trayecto y calibre normales. No se observa linfonodos mediastínicos aumentados de tamaño. No se observa adenopatías axilares. Esqueleto torácico sin lesiones traumáticas ni infiltrativas evidentes.
IMPRESIÓN DIAGNÓSTICA: Examen sin hallazgos de significado patológico.